TOMOGRAFÍA COMPUTADA DE TÓRAX

HALLAZGOS:
Árbol traqueo-bronquial principal permeable. Pulmones adecuadamente insuflados, sin imágenes de condensación ni nódulos. Atelectasias subsegmentarias en los segmentos basales de los lóbulos inferiores de ambos pulmones. Pequeña banda atelectásica en la língula. Superficies pleurales y pericardio sin alteraciones. Corazón de tamaño normal. Grandes vasos mediastínicos de trayecto y calibre normales. No se observan linfonodos mediastínicos aumentados de tamaño. Esqueleto torácico sin lesiones traumáticas ni destructivas evidentes. Cambio degenerativos multisegmentarios la columna dorsolumbar. Alambres de esternotomía continuos en línea media.

IMPRESIÓN DIAGNÓSTICA:
Pequeña banda atelectásica en la língula. Cambios degenerativos de la columna dorsolumbar.